TC de tórax

Hallazgos:
Árbol tráqueo-bronquial principal permeable. Aorta permeable y de calibre normal. El tronco de la arteria pulmonar mide 32 mm. Disminución volumen pulmonar derecho, asociado a extensas imágenes reticulares y bronquiectasias por tracción que comprometen su totalidad. Pulmón izquierdo adecuadamente insuflado, sin imágenes de condensación. Leve atrapamiento aéreo en cortes realizados en espiración. No se observa derrame pleural. No se observa linfonodos mediastínicos aumentados de tamaño. Corazón de tamaño normal. Clips quirúrgicos en hilio pulmonar izquierdo. Calcificación de 3 mm en seno renal izquierdo sugerente de litiasis. Pequeña hernia hiatal por deslizamiento. Fracturas antiguas de 4º y 5º arcos costales posteriores izquierdos.

Impresión:
Control de trasplante pulmonar izquierdo con signos de atrapamiento aéreo. Extensa fibrosis pulmonar derecha.